Informe de TC de tórax
Descripción de hallazgos: Tráquea y bronquios principales permeables, existe oclusión por material hipodenso sugerente de corresponder a tapón mucoso a nivel del bronquio intermediario derecho, con broncograma mucoso distal y atelectasia completa del lóbulo inferior derecho. Atelectasia pasiva del lóbulo inferior izquierdo. Leve derrame pleural bilateral. No observo neumotórax. En el parénquima pulmonar llama la atención la presencia de enfisema de distribución paraseptal y predominio en lóbulos superiores, y algunos focos peribronquiales de aumento de la densidad en vidrio esmerilado asociado a imágenes reticulares. Estructuras vasculares mediastinicas de calibre normal. Corazon de tamaño normal.
Impresión diagnóstica: Oclusión de bronquio intermediario derecho. Derrame pleural. Leve enfisema pulmonar.